Tomografía computada de tórax

Hallazgos:
Árbol traqueo-bronquial principal permeable, con secreciones escasas. No se observa imágenes de condensación ni nódulos sospechosos. Tenues opacidades irregulares parchadas en LSI y LII, de aspecto inflamatorio. Atelectasia subsegmentaria en LM. Nódulo triangular, aplanado, en el lóbulo medio de aproximadamente 6 x 2 mm (imagen 80) de aspecto benigno. Superficies pleurales y pericardio sin alteraciones. Corazón de tamaño normal. Calcificaciones coronarias y en la válvula mitral. Aorta ascendente mide 43 mm. Tronco de la arteria pulmonar de 32 mm. Calcificaciones parietales aorticas. No se observa adenopatías mediastínicas ni hiliares. Esqueleto torácico sin lesiones traumáticas ni infiltrativas evidentes. Pequeña hernia diafragmática posterior derecha, con contenido adiposo.

Impresión:
Sin evidencias de diseminación torácica de su primario conocido. Tenues opacidades irregulares parchadas en LSI y LII, de aspecto inflamatorio Leve dilatación de la aorta ascendente. Arteria pulmonar dilatada. Puede estar en contexto de hipertensión arterial pulmonar. Ateromatosis aorto-coronaria y del anillo mitral.